Tomografía computada de tórax
Hallazgos: Árbol traqueo-bronquial principal permeable. Moderada disminución del volumen del pulmón derecho asociado a bandas atelectásicas lineales en el parénquima y condensación parcial del lóbulo inferior derecho. Pulmón izquierdo bien insuflado. Cavidad pleural derecha reemplazada por líquido y burbujas de aire con una imagen lineal densa en la base pulmonar que impresiona corresponder a material de sutura. Clips metálicos adyacente a pilar diafragmático derecho. Tubo de drenaje ingresando por el espacio intercostal entre la 7ma y 8va costilla derechas, con extremo distal ubicado cercano al aspecto lateral derecho del esternón, presenta leve aumento de atenuación del tejido adiposo peri drenaje a nivel subcutáneo, sin visualizar colecciones asociadas. Superficie pleural izquierda y pericardio sin alteraciones. Corazón de tamaño normal. Grandes vasos mediastínicos de trayecto y calibre normales. Adenopatías paratraqueales derechas y subcarinal de hasta 14 mm. Esqueleto torácico sin lesiones.
Impresión diagnóstica: Control de pleurectomía derecha con cavidad pleural reemplazada con líquido y aire. Atelectasia parcial del pulmón derecho asociada a bandas atelectásicas y condensación parcial del lóbulo inferior derecho. Adenopatías mediastínicas.